TOMOGRAFÍA COMPUTADA DE TÓRAX
HALLAZGOS: Examen técnicamente adecuado, con buena opacificación de la arteria pulmonar y sus ramas. Examen pulmonar con artefactos de movimiento. No se observan defectos de llene en el árbol arterial pulmonar compatibles con trombos. Tronco de la arteria pulmonar de 25 mm de diámetro. Cámaras cardiacas de tamaño conservado, con relación VD/VI < 1. Grandes vasos mediastínicos sin alteraciones. Cánula de traqueostomía bien posicionada. Vía aérea superior permeable. El patrón de relleno alveolar pulmonar difuso persistiendo foco de consolidación en los segmentos basales del lóbulo inferior izquierdo, y opacidades reticulares en el resto de los campos pulmonares, sin cambios significativos respecto estudio previo. Tubo pleural dirigido a vértice derecho, levemente más caudal que en el estudio previo. Mínimo neumotórax derecho. No se observa derrame pleural. Resto del examen sin cambios.
IMPRESIÓN DIAGNÓSTICA: Examen sin evidencias de tromboembolismo pulmonar. Neumonía multifocal sin cambios significativos respecto a tomografía previa. No se observa opacidades pulmonares nuevas. Tubo pleural dirigido a vértice derecho, levemente más caudal que en el estudio previo. Mínimo neumotórax derecho. Resto del examen sin variación.